Tomografía computada de tórax

Descripción de hallazgos:
Vía aérea principal permeable, tubo traqueal en posición baja, a 14 mm de la carina. Han aparecido focos de condensación predominantemente peribroncovasculares en la regiones apicales de ambos pulmones, en el lóbulo medio, en la língula inferior y los lóbulos inferiores. Ha disminuido de densidad y extensión en vidrio esmerilado del lóbulo superior izquierdo. Leve derrame pleural bilateral, de menor cuantía. En la aorta ascendente distal y en el arco aórtico se observa una imagen lineal hiperdensa que pudiera corresponder a flap de disección. Indispensable complementar con estudio contrastado. Leve derrame pericárdico. El catéter de ECMO superior se encuentra en el tronco arterial braquiocefálico derecho, a nivel del origen de la AC común derecha. No se visualiza el trayecto cervical de la AC común a derecha. Aumento de volumen y densidad de las partes blandas cervicales inferiores adyacentes a este catéter. El catéter inferior del ECMO está insinuado en aurícula derecha. Sonda enteral avanzada a estómago. Catéter epicutáneo derecho con extremo distal en aurícula derecha. Linfonodos mediastínicos de leve menor tamaño en examen previo.